Tomografía computada de tórax
Hallazgos: Tráquea y bronquio fuente derecho permeables. Engrosamiento nodular polipoídeo parcialmente calcificado en la pared anterior del bronquio fuente izquierdo, que mide aproximadamente 17 x 3 mm, que determina estenosis del lumen de hasta un 75%. Bronquiectasias cilíndricas y varicosas en ambos lóbulos inferiores, mayor a izquierda. Atelectasias subsegmentarias del segmento lateral del lóbulo medio y lingular inferior, asociada a bronquiectasias cilíndricas. No se identifican focos de condensación ni nódulos sospechosos. Pequeños nódulos calcificados aislados benignos. No se observan derrame pleural ni pericárdico. Corazón de tamaño normal. Calcificaciones coronarias. Grandes vasos mediastínicos permeables y de calibre normal. Origen de la arteria vertebral izquierda en el arco aórtico como variante. Placas de ateromas calcificadas parietales aórticas y de vasos supraaórticos. No se identifican linfonodos mediastínicos, hiliares ni axilares aumentados de tamaño. Nódulo tiroideo hipodenso, heterogéneo, de 10 mm en el lóbulo izquierdo. Hernia hiatal por deslizamiento, sin signos de complicación. No se identifican lesiones óseas de aspecto agresivo.
Impresión: Engrosamiento parietal nodular parcialmente calcificado del bronquio fuente izquierdo, que determinan estenosis significativa del lumen. Bronquiectasias bilaterales, de predominio en el lóbulo inferior izquierdo. Ateromatosis aortocoronaria y supraaórtica. Nódulo tiroideo izquierdo. Hernia hiatal.